Tomografía computada de tórax

Descripción de hallazgos:
Tronco de arteria pulmonar dilatado a 38 mm. Ramas principales permeables. La mayor parte de las imagenes de tromboembolismo visibles en el estudio previo se han resuelto, persiste defectos residuales en rama subsegmentaria del lóbulo superior derecho segmento anterior, segmento medial del lóbulo medio (oclusiva con disminución de calibre) y un pequeño defecto central no oclusivos en rama basal medial del lóbulo inferior derecho. Corazón de tamaño normal, no observo dilatación del VD. Calcificación severa de arterias coronarias. Calcificación leve de la válvula aórtica. Leve calcificación del arco aórtico. Tráquea y grandes bronquios permeables, parénquima pulmonar bien insuflados, sin imágenes de condensación. Placas pleurales calcificadas bilaterales, sin cambios. No observo adenopatías mediastínicas ni hiliares.

Impresión:
Control de tromboembolismo pulmonar que demuestra resolución de la mayor parte de los defectos visible en estudio previo, persiste un defecto oclusivo en rama para el lóbulo medio, y pequeños defectos suboclusivos residuales según lo descrito, no observo nuevas imágenes de tromboembolismo. Signos de hipertensión pulmonar. Placas pleurales calcificadas que sugieren enfermedad pleural benigna por exposición al asbesto. Ateromatosis aórtica y coronaria. Incipiente esclerosis cálcica de la válvula aórtica.